TC DE TÓRAX
HALLAZGOS: Árbol traqueobronquial principal permeable. Presencia de numerosos nódulos sólidos de distribución aleatoria, uno de 5 mm en segmento anterior LSI (158), otro de 5 mm en segmento medial de LM (182), otro de 6 mm en segmento medial de LM (202) y múltiples otros nódulos menores a 4 mm. No se observa focos de condensación ni vidrio esmerilado. No obsevo derrame pericárdico. Pleura de aspecto normal, sin derrame pleural. Corazón de tamaño normal. Tronco de la arteria pulmonar mide 23 mm. Aorta y vasos supraaórticos de aspecto y calibre normal. Linfonodos mediastínicos, hiliares y axilares menores de 10 mm. Pared torácica sin lesiones traumáticas ni infiltrativas. Columna dorsal con nódulos de Schmorl en múltiples cuerpos vertebrales.
IMPRESIÓN: Nódulos pulmonares sólidos compatibles con metástasis.